Hallazgos: Vía aérea principal permeable. No se observan imágenes de condensación. Opacidades reticulares pulmonares bilaterales, de predominio basal y periférico, asociadas a bronquiectasias y bronquiolectasias por tracción, que no han variado significativamente respecto a examen previo. No se observa panalización. Algunas imágenes quísticas pulmonares bilaterales, sin cambios. Atelectasia del lóbulo medio, sin variaciones. No se observa derrame pleural. Grandes vasos mediastínicos de calibre normal, con algunas placas de ateroma parcialmente calcificadas aórticas. Corazón de tamaño normal. Linfonodos hiliares y mediastínicos sin cambios. Reservorio de quimioterapia en pared torácica anterior izquierda, con catéter con extremo en vena cava superior.
Impresión: Enfermedad pulmonar difusa, con elementos de fibrosis, estable respecto a exámenes previos. Resto del estudio sin variaciones significativas.